Tomografía computada de tórax
Hallazgos: Se logra adecuado contraste a nivel de arteria pulmonar. La arteria pulmonar se encuentra de calibre normal, a nivel de su tronco, mide hasta 23 mm. Se identifica un defecto de llene a nivel de la arteria pulmonar en su rama descendente interlobar izquierda, que se extiende hacia las ramas para el segmento superior del lóbulo inferior izquierdo y una rama lingular, los cuales son compatibles con trombos a este nivel. Otro defecto en rama basal posterior derecha del LID. La relación ventrículo derecho - ventrículo izquierdo es menor a 1. Aorta torácica de trayectos y calibres normales. Corazón de tamaño normal, sin derrame pericárdico. Bandas atelectásicas y pequeña condensación periferica a nivel basal posterior izquierdo. No observo linfonodos mediastínicos aumentados de tamaño. Tráquea y árbol bronquial principal de calibres conservados y permeables. No hay signos de neumoperitoneo ni derrame pleural.
Impresión: Examen positivo para tromboembolismo pulmonar agudo a nivel de ramas interlobares descendentes izquierdas, lingular y basal posterior del LID, sin signos de sobrecarga ventricular.